TC DE TÓRAX

DESCRIPCIÓN DE HALLAZGOS:
Aorta torácica permeable y de calibre conservado, con algunas placas de ateroma parietales, especialmente en el arco. No se observa imágenes parietales espontáneamente hiperdensas ni flap de disección. Troncos supraaórticos permeables y de calibre normal. Origen del tronco celiaco, arteria mesentérica superior y arterias renales sin alteraciones y permeables. Tronco de la arteria pulmonar de calibre normal. Corazón de tamaño normal. Calcificaciones en arterias coronarias. Linfonodos mediastínicos de tamaño normal. Vía aérea principal permeable. No se observa imágenes de condensación. No se observa derrame pleural ni neumotórax. Venas cava superior e inferior y venas del cuello permeables. Aumento de tamaño difuso de la glándula tiroides, con algunas imágenes nodulares hipodensas y calcificaciones puntiformes.

IMPRESIÓN:
Ateromatosis cálcica aórtica y de arterias coronarias. Bocio nodular.